INFORME DE TC DE TÓRAX

HALLAZGOS:
Tráquea y bronquios principales permeables. Se han resuelto casi completamente los focos de condensación bilaterales, actualmente el compromiso pulmonar ha evolucionado a opacidades en vidrio esmerilado en la misma distribución y leve menor extensión que en exámenes anteriores, con imágenes quísticas interpuestas que no han variado, disminución de volumen y dilatación bronquial asociada. En los lóbulos superiores persisten los nódulos centrolobulillares en vidrio esmerilado sin cambios significativos. Derrame pleural laminar bilateral. Corazón de tamaño normal. Pericardio fino. Grandes vasos mediastínicos de trayecto y calibre normal. Ateromatosis aórtica. No se observan linfonodos mayores de 10 mm. Esqueleto tóracico sin lesiones traumáticas ni destructivas. Resto del estudio sin cambios.